Tomografía computada de tórax

Hallazgos:
Árbol tráqueo-bronquial principal permeable. Pulmones bien insuflados, sin imágenes de condensación ni nódulos sospechosos. No se observa derrame pleural. No se observa linfonodos mediastínicos aumentados de tamaño. Grandes vasos mediastínicos de trayecto y calibre normal. Como variante anatómica se observa origen de la arteria carótida común izquierda desde tronco braquiocefálico derecho. Corazón de tamaño normal. Fractura no desplazada de rasgo transverso en el tercio medio del cuerpo esternal. Fractura conminuta de cuerpo vertebral D6 no desplazada y fractura de rasgo transverso no desplazada de cuerpo vertebral D8.

Impresión:
Fractura no desplazada de esternon. Fracturas de cuerpos vertebral D6 y D8 según lo descrito.